Tomografía computada de tórax

Hallazgos:
En el territorio vascular pulmonar no se observan signos de tromboembolismo pulmonar agudo. En la arteria para el lóbulo inferior derecho, en los segmentos basales, se observa una disminución del calibre con una membrana, asociado a dilatación post estenótica, hallazgo que estaba presente en una tomografía del año 2010. No se observan signos de tromboembolismo pulmonar agudo. El tronco de la arteria pulmonar mide 27 mm. Corazón aumentado de tamaño a expensas de las cavidades derechas. Aorta torácica de calibre normal. Linfonodos mediastínicos con calcificación central, sospechoso de un proceso granulomatoso previo. Leve dilatación de arterias bronquiales. Traquea y bronquios permeables, de calibre conservado. Engrosamiento bronquial bilateral. Dilatación de los vasos pulmonares hasta la periferia sospechoso de un síndrome hepato pulmonar. En el lóbulo medio se observa estructuras vasculares arrosariadas que comunican la circulación arterial y venosa compatibles con una malformación, arterio venosa a este nivel. En la pared anterior izquierda se observan dos nódulos cutáneos, el mayor de ellos de 15 mm.

Impresión diagnóstica:
Examen negativo para trombo embolismo pulmonar. Estenosis en la arteria para el lóbulo inferior derecho, con dilatación post estenótica, que estaba presente en estudio anterior del año 2010. Hallazgos concordantes con síndrome hepato pulmonar. Malformación arterio venosa en el lóbulo medio. Cardiomegalia sospechosa de sobrecarga de presión en las cavidades derechas.